Tomografía computada de tórax

Hallazgos:
Árbol traqueo-bronquial principal permeable. Se ha retirado la endoprótesis metálica esofágica. Persiste la sonda enteral con extremo infradiafragmático. Colección adyacente a la unión gastroesofágica de paredes mal delimitadas asociada a aumento de densidad del tejido adiposo periesofágico, de menor tamaño respecto al estudio previo. Esta colección presenta medio de contraste y burbujas en su espesor y se comunican con el espacio pleural derecho. Este derrame impresiona de menor volumen respecto a estudio previo, con burbujas de aire y medio de contraste en su interior, proveniente del sitio de perforación esofágica. Persiste el engrosamiento y realce de las hojas pleurales. Los tubos de drenaje que ingresan por el abdomen hacia el mediastino, persisten en su ubicación en la región paraesofágica izquierda y en el espacio pleural derecho posteromedial. Se ha retirado el tubo pleural apical derecho. Reabsorción del derrame pleural izquierdo. Se ha resuelto el neumotórax izquierdo. Disminución de la atelectasia del lóbulo inferior derecho y desaparición de la atelectasia parcial del lóbulo inferior izquierdo. No se observa derrame pericárdico. No han aparecido condensaciones. Adenopatías mediastínicas de similar tamaño respecto a estudio previo. Catéter yugular derecho con extremo distal en vena cava superior. Resto del examen sin cambios significativos.

Impresión:
Colección mediastínica paraesofágica inferior, de menor tamaño respecto a estudio previo, con fístula hacia el espacio pleural derecho, según lo descrito. Resolución del derrame pleural y del neumotórax laminar izquierdo. Retiro de la endoprótesis metálica esofágica y del drenaje pleural apical derecho. Resto sin cambios significativos.